Tomografía computada de tórax
Descripción de hallazgos: Leve artefacto de movimiento respiratorio. Adecuado contraste de arteria pulmonar y ramas principales. No se observa defectos de llene sugerentes de trombos. Tronco de la arteria pulmonar de calibre normal, mide 23 mm. Corazón de tamaño conservado, con una relación VD-VI menor de uno. Calcificaciones en arterias coronarias. Aorta torácica de calibre normal, con placas de ateroma parietales calcificadas. Linfonodos supraclaviculares izquierdos, paratraqueales superiores e inferiores derechos, prevasculares y subcarinales de hasta 8 mm. Catéter central derecho con extremo en el tronco venoso braquiocefálico. Vía aérea principal permeable. Tubo traqueal con extremo a 34 mm de la carina. Atelectasia parcial de los lóbulos inferiores y del segmento posterior del lóbulo superior derecho. Enfisema centroacinar en el lóbulo superior derecho. Leve engrosamiento del intersticio axial bilateral y septal bibasal. Derrame pleural bilateral mayor a derecha, este último asociado a leve engrosamiento pleural difuso y con algunas burbujas de gas en su espesor, de significativa menor cuantía que en estudio previo. Leve neumotórax derecho. Tubo de drenaje con extremo en la región póstero-superior del espacio pleural derecho. Sonda enteral con extremo infradiafragmático. Imagen lítica de aspecto no agresivo en el cuerpo vertebral D2.
Impresión: Examen sin evidencias de tromboembolía pulmonar. Derrame pleural bilateral, con significativa disminución de cuantía a derecha. Leve neumotórax derecho. Ateromatosis cálcica aórtica y de arterias coronarias.